Informe de TC de tórax

Descripción de hallazgos:
Tubo traqueal con extremo distal a 16 mm de la carina. Árbol traqueobronquial principal permeable, con secreciones a nivel del bronquio fuente derecho. Persisten las atelectásicas de los lóbulos inferiores, actualmente completas. Han disminuido las bandas atelectásicas presentes previamente en lóbulos superiores, lóbulo medio y língula. También ha disminuido significativamente de magnitud el foco de vidrio esmerilado del segmento anterior del lóbulo superior derecho. Derrame pleural bilateral, de moderada cuantía a derecha y leve a izquierda, con atenuación de agua, mayor que en estudio previo. Pericardio sin alteraciones. Corazón de tamaño normal. Grandes vasos mediastínicos de trayecto y calibre conservado. Catéteres venosos yugular y subclavio derechos, con su extremo distal insinuado en aurícula derecha. No se observa linfonodos mediastínicos aumentados de tamaño. Sonda enteral con su extremo distal a nivel del cuerpo gástrico. Esqueleto torácico sin evidencias de lesiones traumáticas o infiltrativas. Aumento de densidad de partes blandas de la pared torácica posterior compatible con edema.

Impresión:
Atelectasia de los lóbulos inferiores. Derrame pleural bilateral, moderado a derecha y leve a izquierda, mayor que en examen previo. Tubo traqueal en posición baja.